INFORME DE TC DE TÓRAX

DESCRIPCIÓN DE HALLAZGOS:
Vía aérea principal permeable. Pequeñas salientes de perfil posteriores de la tráquea proximal, que pueden corresponder a divertículos. No se observa imágenes de condensación. Al menos cuatro nódulos pulmonares derechos de hasta 4 mm, algunos de ellos parcialmente calcificados y otros en localización subpleural. Opacidades reticulares de predominio periférico y basal, asociadas a bronquiectasias y bronquiolectasias por tracción, con escasa panalización. No se observa derrame pleural ni neumotórax. Aumento de calibre del tronco de la arteria pulmonar, mide 36 mm. Aorta de calibre conservado con algunas placas de ateroma parietales y en troncos supraaórticos. Elongación y tortuosidad de la arteria carótida común izquierda. Corazón levemente aumentado de tamaño, con crecimiento biauricular. Calcificaciones en arterias coronarias. No se observan linfonodos mayores de 10 mm. Linfonodos mediastínicos derechos calcificados.

IMPRESIÓN DIAGNÓSTICA:
Signos de enfermedad pulmonar difusa, con elementos de fibrosis, cuyas características son compatibles con UIP. Nódulos pulmonares derechos de naturaleza indeterminada. Aumento de calibre de la arteria pulmonar, hallazgo que en contexto de enfermedad intersticial tiene bajo valor predictor de hipertensión pulmonar. Ateromatosis cálcica aórtica y de arterias coronarias.